Informe de TC de tórax

Descripción de hallazgos:
Artefactos de movimiento. Pequeño traqueocele posterior derecho. Árbol tráqueo-bronquial principal permeable, se observa aumento de grosor de las paredes de ambos bronquios fuentes, con discreta disminución de calibre del bronquio intermedio y leve dilatación de bronquios segmentarios y subsegmentarios el lóbulo superior derecho con algunas imágenes de tapones mucosos. Enfisema paraseptal en loulos superiores. Engrosamientos pleuropulmonares en ambos lóbulos superiores. Grandes vasos mediastínicos de trayecto y calibre normal. Nódulo espículado con densidad de partes blandas con broncograma aéreo de aproximadamente 12 mm en el segmento lateral del lóbulo inferior derecho. Nódulo con broncograma aéreo de 15 mm en el segmento basal anteromedial del lóbulo inferior izquierdo, asociado a densidades centrolobulillares en el parénquima pulmonar adyacente, algunos con configuración en árbol en brote, compatibles con cuadro inflamatorio de la vía aérea pequeña. No se observa derrame pleural. No se observa linfonodos mediastínicos aumentados de tamaño. Corazón de tamaño normal. No se observan alteraciones del esqueleto torácico.

Impresión:
Nódulos pulmonares del lóbulo inferior derecho, con características sospechosas de lesión neoplásica. El nódulo de la base izquierda puede corresponder a lesión inflamatoria por lo que se sugiere controlar. Engrosamientos pleuropulmonares en las regiones superiores de amnos campos pulmonares plantean el diagnóstico de fibroelastosis. Enfisema pulmonar leve.